Hallazgos: Artefacto por movimiento cardíaco y respiratorio, que disminuye la calidad de imagen. Adecuado contraste de la arteria pulmonar, aunque menor contraste de las ramas subsegmentarias. En estas condiciones, no se observa defectos de llene sugerentes de trombos. El tronco arteria pulmonar de calibre normal, mide 26 mm. Corazón normal, no se observa derrame pericárdico. Derrame pleural laminar derecho. No se observa adenopatías. Vía aérea principal permeable. No se observa focos de condensación ni nódulos pulmonares de aspecto sospechoso. Bandas atelectásicas bibasales. Esqueleto torácico sin lesiones de aspecto agresivo.
Impresión: Sin evidencias de tromboembolismo pulmonar. Derrame pleural laminar derecho.